Informe de TC de tórax
Descripción de hallazgos: Vía aérea principal permeable. No se observa imágenes de condensación. Densidades reticulares bilaterales de distribución periférica asociadas a tenue vidrio esmerilado, que comprometen predominantemente los segmentos pulmonares basales, língula y lóbulo medio, con aisladas bronquiolectasias por tracción. No se observa panalización. Opacidades apicales pleuroparenquimatosas bilaterales, de aspecto cicatricial. Nódulo apical derecho de 7 mm (imagen 44), nódulo de 5 mm en segmento apicoposterior del lóbulo superior izquierdo (imagen 73). Nódulo calcificado de 7 mm en el lóbulo superior izquierdo, benigno. Corazón de tamaño normal. Grandes vasos mediastínicos de calibre y trayecto conservados. Placas ateromatosas en aorta descendente, algunas de ellas parcialmente calcificadas. Adenopatía paratraqueal inferior izquierda. Linfonodos calcificados subcarinales. Esqueleto torácico sin lesiones de aspecto destructivo. Lesiones hipodensas hepáticas de hasta 13 mm, posiblemente quísticas.
Impresión: Enfermedad pulmonar intersticial difusa, con escasos elementos de fibrosis, con patrón de posible UIP, probablemente secundario a enfermedad de base. Nódulos pulmonares en lóbulos superiores, de aspecto indeterminado. Pequeña adenopatía paratraqueal inferior izquierda. Ateromatosis aórtica.